INFORME DE TC DE TÓRAX
HALLAZGOS: Vía aérea principal permeable. Pulmonares poco insuflados. Extenso vidrio esmerilado en todos los lóbulos pulmonares de predominio periférico con focos de condensación segmentarios en ambos lóbulos inferiores. Se asocian a engrosamiento intra e interlobulillar (patrón de empedrado) y en algunos casos patrón perilobulillar. No identifico nódulos sospechosos. No se identifica derrame pleural ni neumotórax. Grandes vasos mediastínicos de trayecto y calibre normal. Ateromatosis aórtica, supra aórticas y de arterias coronarias. No se identifican adenopatías mediastínicas. Esqueleto torácico sin lesiones de aspecto agresivo. Cambio degenerativo de la columna dorsal. Calcificaciones en bursas subacromiales-subdeltoideas. Pequeño adenoma suprarrenal izquierdo de 9 mm. Algunas cicatrices renales a izquierda.
IMPRESIÓN DIAGNÓSTICA: Neumonía multifocal con patrón altamente sugerente de COVID 19. Ateromatosis aórtica, supra aórticas y de arterias coronarias.